Informe de TC de tórax
Hallazgos: Vía aérea principal permeable: No se observan focos de condensación. Nódulo en vidrio esmerilado de 9 mm en el LSD (imagen 147). Bandas atelectásicas en lóbulo medio, língula y ambas bases. Pequeño foco de fibrosis cortical periosteofitos en el LID. Superficie pleural y pericárdica sin alteraciones. Corazón de tamaño normal. No se observa derrame pericárdico. Grandes vasos mediastínicos de calibre y trayecto conservado. No se observa linfonodos mediastínicos mayores a 10 mm de diámetro. Esqueleto torácico sin lesiones traumáticas ni agresivas evidentes. Hernia hiatal por deslizamiento de tamaño considerable.
Impresión: Nódulo en vidrio esmerilado de naturaleza indeterminada. Bandas atelectásicas en lóbulo medio, língula y ambas bases. Gran hernia hiatal por deslizamiento.